Tomografía computada de tórax
Hallazgos: Aorta torácica de calibre normal en todos sus segmentos. No se identifican flap de disección, hematomas ni estenosis significativas. Troncos vasculares supraaórticos de configuración habitual, permeables y de calibre conservado. Como variante la arteria vertebral izquierda nace del arco aórtico. Tronco de la arteria pulmonar de calibre normal, mide 29 mm. Corazón de tamaño conservado. Pericardio fino, sin derrame. Leve derrame pleural derecho, con densidad líquida, sin signos de loculación. Vía aérea central principal permeable. Parénquima pulmonar sin imágenes de condensación ni nódulos sospechosos mayores de 6 mm. No se observa neumotórax. Opacidades atelectásicas bilaterales mayores en las bases pulmonares, con atelectasia subsegmentaria de los segmentos basales posterior y lateral del lóbulo inferior derecho. No identifico adenopatías mediastínicas, hiliares ni axilares. Esqueleto torácico sin lesiones de aspecto agresivo evidentes.
Impresión diagnóstica: Estudio vascular torácico sin hallazgos patológicos significativos. Leve derrame pleural derecho asociado a atelectasias basales.